TC de tórax

Descripción de hallazgos:
Árbol traqueo-bronquial principal permeable. Pulmones bien insuflados, sin imágenes de condensación ni nódulos. Atelectasias subsegmentarias bibasales. No se observa derrame pleural. Corazón aumentado de tamaño. Pericardio sin derrame. Calcificaciones de los planos valvulares aórtico y mitral. Aumento de calibre de la aorta ascendente, mide 40 mm de diámetro. Ateromatosis cálcica aórtica, con extensión a troncos supraaórticos. Dilatación del tronco de la arteria pulmonar, mide 33 mm de diámetro. No se observan linfonodos mediastínicos aumentados de tamaño. Esqueleto torácico sin lesiones traumáticas ni infiltrativas evidentes.

Impresión diagnóstica:
Cardiomegalia. Signos de valvulopatía aórtica y mitral. Dilatación de la aorta ascendente. Ateromatosis cálcica aórtica y de troncos supraaórticos. Dilatación del tronco de la arteria pulmonar que puede estar en el contexto de hipertensión pulmonar.